HALLAZGOS: Árbol traqueo-bronquial principal permeable. Parénquima pulmonar sin imágenes de condensación. Nódulo pulmonar sólido subpleural de 4 mm en el segmento apical del LSD (imagen 75), sin cambios. No se observa otros nódulos. Superficies pleurales y pericardio sin alteraciones. Corazón de tamaño conservado. Calcificaciones coronarias. Grandes vasos mediastínicos de trayecto y calibre normal. Linfonodos mediastínicos de tamaño conservado. No se observa lesiones óseas infiltrativas. Secuelas de fracturas costales anteriores derechas.
IMPRESIÓN: Sin evidencias de diseminación secundaria. Ateromatosis coronaria.